INFORME DE TC DE TÓRAX
HALLAZGOS: Árbol traqueo-bronquial principal permeable. Compromiso parenquimatoso bilateral difuso, caracterizado por áreas de vidrio esmerilado de predominio periférico, algunas de ellas condensantes. No se identifican nódulos sospechosos. Superficies pleurales y pericardio sin alteraciones. Corazón de tamaño normal. Grandes vasos mediastínicos de trayecto y calibre normales. Ateromatosis aórtica. Adenopatía paratraqueal superior izquierda de 11 mm. Esqueleto torácico sin lesiones de aspecto agresivo. En los cortes visibles del abdomen, se identifica disminución difusa de la densidad hepática.
IMPRESIÓN DIAGNÓSTICA: Hallazgos altamente sugerentes de neumonía por COVID 19. Adenopatía mediastínica, inespecífica. Esteatosis hepática.